Hallazgos: Árbol traqueo-bronquial principal permeable. Pulmones bien insuflados, No se observa imágenes de condensación. Pequeños nódulos calcificadosbilaterales, benignos. No se observa nódulos mayores de 5 mm. Fino retículo subpleural pulmonar bilateral, con algunas bronquiolectasias aisladas en el lóbulo inferior derecho. No se observa panalización. Superficies pleurales y pericardio sin alteraciones. Corazón de tamaño normal. Grandes vasos mediastínicos de trayecto y calibre normal. No se observa linfonodos mediastínicos aumentados de tamaño. No se observan lesiones óseas traumáticas ni destructivas. Nódulo tiroideo derecho hipodenso de 6 mm.
Impresión: Examen sin hallazgos compatibles con metástasis de primario conocido. Signos de enfermedad pulmonar intersticial inicial. Nódulo tiroideo derecho.